Tomografía computada de tórax
Hallazgos: Extensa condensación del lóbulo superior derecho, donde han aparecido al menos 3 imágenes quísticas de hasta 2 cm de diámetro, en el segmento apical, anterior y posterior, compatibles con cavitaciones. Aumento del derrame pleural derecho, que en la actualidad es severo, asociado a realce pleural y algunas burbujas de gas en la porción declive, con atelectasia completa del lóbulo inferior ipsilateral. Ha disminuido el compromiso de la língula, descrito en examen previo. Leve derrame pleural izquierdo, asociado a atelectasias subsegmentarias basales. Árbol traqueo bronquial principal permeable. Estructuras vasculares mediastínicas sin alteraciones. Corazón de tamaño normal. No se observa derrame pericárdico. Incidentalmente en cortes abdominales se observan imágenes hipodensas cuneiformes en el bazo.
Impresión: Extenso derrame pleural derecho con atelectasia de lóbulos inferior y parte del medio, de mayor cuantia respecto a estudio previo, derrame pleural izquierdo de leve cuantía. Condensación de lóbulo superior con pequeña imagen sugerente de cavitación en lóbulo superior derecho. Imágenes compatibles con infartos esplénicos.